TC de tórax
Antecedentes: Control EPD con insuficiencia respiratoria.
Hallazgos: Han disminuido los focos de vidrio esmerilado y algunos de ellos han evolucionado focos de condensación de menor volumen. Las áreas de condensación presentan dilatación bronquial y bronquiolar, de aspecto arrosariado con opacidades lineales irregulares adyacentes. No se han agregado otros focos de relleno alveolar. No se observa derrame pleural. Aorta torácica y arteria pulmonar sin cambios dilatación de aorta ascendente. Corazón de tamaño normal. No se observan adenopatías mediastínicas o hiliares. Estructura ósea sin lesiones.
Impresión: Disminución de la extensión del compromiso alveolar con evolución a un patrón de organización de los focos de condensación. Se sugiere controlar.